INFORME DE TC DE TÓRAX
HALLAZGOS: Árbol traqueobronquial principal permeable. No se identifican focos de condensación. Los nódulos para cisurales derechos, no presentan cambios significativos, miden 9 y 5 mm (imágenes 132 y 157). No se identifica derrame pleural ni pericárdico. Corazón de tamaño normal. Grandes vasos mediastínicos sin alteraciones. No han aparecido adenopatías mediastínicas ni hiliares. No se observan lesiones traumáticas ni destructivas en el esqueleto torácico.
IMPRESIÓN DIAGNÓSTICA: Nódulos cisurales derechos, sin cambios, de aspecto benigno, corresponden a linfonodos intrapulmonares.